TOMOGRAFÍA COMPUTADA DE TÓRAX

HALLAZGOS:
Examen técnicamente adecuado, con buena opacificación de la arteria pulmonar y sus ramas. Se ha resuelto el trombo del segmento lateral del lóbulo inferior izquierdo. Persisten los restantes defectos de llene multisegmentarios compatibles con trombos en ramas para el segmento medial del lóbulo medio, língula, segmento basal lateral y basal posterior del LID. La mayoría de estos defectos de llene impresionan de aspecto crónico. Se ha agregado un defecto de llene de menor densidad y más central, en el segmento posterior del lóbulo superior derecho, que impresiona corresponder a un trombo más reciente. Dilatación de arterias bronquiales bilaterales de hasta 5 mm, que no ha variado significativamente. Tronco de la arteria pulmonar de 25 mm de diámetro. Cámaras cardiacas de tamaño conservado, con relación VD/VI < 1. Grandes vasos mediastínicos de calibre y trayecto normales. No se observa derrame pleural significativo ni pericárdico. Árbol traqueo-bronquial permeable. Pulmones poco insuflados, con atelectasia subsegmentaria bibasales. No se observan imágenes de condensación ni nódulos mayores de 4 mm. Resto sin cambios.

IMPRESIÓN DIAGNÓSTICA:
Hallazgos compatibles con tromboembolismo pulmonar crónico, con escasos elementos agudos sobreagregados, sin signos de sobrecarga ventricular derecha. Dilatación de arterias bronquiales.